TC de tórax
Hallazgos: Árbol traqueo-bronquial principal permeable. No se observa imágenes de condensación. No han aparecido nódulos mayores a 4 mm. Superficies pleurales y pericardio sin alteraciones. No se observa derrame pleural. Corazón de tamaño normal. Grandes vasos mediastínicos de calibre conservado. Vasos supraarticos con las dos primeras ramas en configuración bovina. No se observa linfonodos mediastínicos, supraclaviculares ni axilares aumentados de tamaño. Esqueleto torácico sin lesiones traumáticas ni infiltrativas evidentes Reservorio de quimioterapia en región pectoral izquierda, con extremo distal insinuado en vena cava superior
Impresión: Examen sin evidencias de diseminación secundaria torácica.